DESCRIPCIÓN DE HALLAZGOS:
La raíz aórtica mide aproximadamente 3 cm a nivel del anillo, 3.5 cm en la porción sinusal y 3.1 cm en la unión sino-tubular. Aorta ascendente discretamente dilatada. Mide aproximadamente 4 cm en su tercio medio y 3.5 cm a nivel de la emergencia del tronco arterial braquiocefálico. La aorta descendente mide 3,4 cm de diámetro en su tercio proximal, 2,9 cm en su tercio medio y 2,6 cm en su tercio distal. Abundantes placas ateromatosas calcificadas en arco aórtico y aorta descendente. Tronco arterial braquiocefálico derecho tortuoso. Pequeño traqueocele en la pared póstero lateral de la traquea proximal. El árbol traqueo bronquial principal se observa permeable. Cámaras cardíacas de tamaño normal. No se observa derrame pericárdico. Pequeñas imagen nodulares de aspecto residual en segmento apical del lóbulo superior derecho. No se observa derrame pericárdico. Espondilosis dorsal.